Tomografía computada de tórax
Hallazgos: Árbol tráqueo-bronquial principal permeable. Grandes vasos mediastínicos de trayecto y calibre normal. Arteria pulmonar mide 30 mm, aorta descendente 32mm y aorta ascendente mide 40 mm. No se observan imágenes sugerente de hematoma intramural. Escasa calcificaciones parietales aórticas. Pulmones bien insuflados. Presentan en ambas bases imágenes lineales de atelectasias subsegmentarias. Nódulo calcificado en segmento apical derecho, benigno. Nódulo de 5 mm en segmento superior del LID. Nódulo de 5 mm en segmento lateral del LM. Nódulo de 4 mm en segmento lingular inferior del LSD. No se observa derrame pleural. No se observa linfonodos mediastínicos aumentados de tamaño. Corazón de tamaño normal. En cortes bajos se observa disminución del parénquima renal mayor a izquierda asociado a nefrolitiasis bilateral. Pequeño lesión hipodensa exofítica compatible con quiste renal.
Impresión: Atelectasias subsegmentarias bibasales, como fenómeno hipoventilatorio. Nódulos pulmonares.